Informe de TC de tórax

Hallazgos:
Árbol traqueo-bronquial principal permeable. Leve engrosamiento bronquial difuso. Leve enfisema paraseptal y centroacinar de predominio en lóbulos superiores. No se observan focos de condensación ni áreas en vidrio esmerilado. Nódulo poligonal basal derecho de 4mm. Granuloma calcificado en el lóbulo medio de 5 mm y otro nódulo de 4mm parcialmente calcificado en segmento anterior del LSD. Superficies pleurales y pericardio sin alteraciones. Corazón de tamaño normal. Grandes vasos mediastínicos de trayecto y calibre normales. Fina calcificación parietal en el arco aórtico y en origen de la arteria subclavia derecha. No se observan linfonodos mediastínicos mayores de 10mm. Espondilosis dorsal. Esqueleto torácico sin lesiones de aspecto agresivo.

Impresión diagnóstica:
Examen sin hallazgos de neumonía viral. Leve enfisema pulmonar. Ateromatosis cálcica aórtica y de la arteria subclavia derecha.